Informe de TC de tórax

Hallazgos:
Árbol traqueo-bronquial principal permeable. No se observa imágenes de condensación. Múltiples nódulos pulmonares sólidos bilaterales, que en su mayoría presentan disminución de tamaño, dentro de los cuales destacan: el nódulo del segmento anteromedial del lóbulo inferior izquierdo que mide 13 mm (imagen 234; previo 15 mm) y el nódulo subpleural del lóbulo superior derecho que mide 12 mm (imagen 132; previo 13 mm). Además se observa una disminución de la tendencia a la cavitación exhibida por los nódulos de mayor tamaño descritos en el estudio previo. En particular, el nódulo del segmento basal anterior del lóbulo inferior derecho que actualmente mide 16 mm (imagen 185; previo 19 mm) y presenta exclusivamente componente sólido (previamente cavitado). Por otra parte, el nódulo del segmento lingular superior actualmente mide 15 mm (imagen 130; previo 19 mm) y persiste cavitado. No han aparecido nuevos nódulos pulmonares sospechosos. Incidentalmente se observa un defecto de llene en el origen de las arterias pulmonares segmentarias basal lateral y posterior derechas, con aspecto de trombos. Pericardio sin alteraciones. No se observa derrame pleural. Corazón de tamaño normal. Grandes vasos mediastínicos de trayecto y calibre normales. No se observa linfonodos mediastínicos aumentados de tamaño. Esqueleto torácico sin lesiones traumáticas ni infiltrativas. Reservorio de quimioterapia en región pectoral derecha con catéter con extremo distal en vena cava superior.

Impresión:
Tromboembolismo pulmonar segmentario basal derecho. Leve disminución de tamaño de los nódulos pulmonares sólidos bilaterales que se controlan. Uno de ellos previamente cavitado es actualmente sólido. No han aparecido nuevos nódulos pulmonares sospechosos.